Informe de TC de tórax
Hallazgos: Vía aérea principal permeable. No se observa focos de condensación. El nódulo sólido del segmento basal lateral del lóbulo inferior izquierdo periférico de 6 mm no ha variado significativamente (5.8 mm en 2017). No han aparecido otros nódulos. Persiste vidrio esmerilado periférico bilateral, con predominio basal, sin bronquiectasias por tracción ni panal, sin variaciones. Grandes vasos mediastínicos permeables y de calibre normal. Placas de ateroma parietales aórticas y en el origen de la arteria subclavia izquierda. Corazón de tamaño normal, no se observa derrame pericárdico. Tiroides aumentada de tamaño, con nódulos bilaterales y calcificaciones a izquierda. No se identifican adenopatías. Calcificaciones pequeñas mamarias. Sin lesiones óseas de aspecto agresivo.
Impresión: Examen sin variaciones significativas respecto a estudio previo.